Descripción de hallazgos: Árbol traqueo-bronquial principal permeable. No se observan focos de condensación. Pequeños nódulos pulmonares: de 5 mm en lóbulo medio (Imagen 191), de 4 mm en segmento apicosposterior del LSI (Imagen 47) y de 4 mm en el segmento basal lateral de LII (Imagen 205). Focos parcheados de atenuación en vidrio esmerilado, de predominio periférico y basal, asociados a retículo fino con algunas bronquiectasias y bronquiolectasias por tracción. No se observa panal. Focos aislados de enfisema pulmonar, paraseptal, apical, bilateral. Superficies pleurales y pericardio sin alteraciones. Corazón de tamaño normal. Grandes vasos mediastínicos de trayecto y calibre normales. Leve ateromatosis aórtica y coronaria. No se observan linfonodos mediastínicos aumentados de tamaño. Granuloma hepático calcificado. Algunas calcificaciones del parénquima pancreático.
Impresión: Enfermedad pulmonar difusa, con escasos elementos de fibrosis. La asociación con dilatación esofágica hace necesario plantear la posibilidad de enfermedad del tejido conectivo (esclerodermia). Mínimo enfisema pulmonar, paraseptal. Pequeños nódulos pulmonares de naturaleza indeterminada. Ateromatosis aortocoronaria leve. Pequeña hernia hiatal, sin signos de complicación actual.